HALLAZGOS: Árbol traqueo-bronquial principal permeable. No se observa imágenes de condensación. Persisten los nódulos pulmonares bilaterales de distribución aleatoria, sin evidenciarse variaciones significativas en su tamaño, a modo de ejemplo los mayores localizados en el LII de 10 mm y en el Lóbulo medio de 7 mm. No se evidencia aparición de nuevos nódulos. Superficies pleurales y pericardio sin alteraciones. Corazón de tamaño normal. Dilatación de la aorta ascendente conocida de hasta 41 mm, sin cambios. Resto de grandes vasos mediastínicos de trayecto y calibre normales. Placas ateromatosas calcificadas en aorta descendente y vasos coronarios. No se observa linfonodos mediastínicos aumentados de tamaño. Esqueleto torácico sin lesiones destructivas. Leve disminución de altura de la plataforma superior del cuerpo vertebral de T11. Se ha retirado el catéter venoso yugular derecho, no hay representación de este vaso.
IMPRESIÓN: Nódulos pulmonares bilaterales, sin cambios respecto a estudio previo. Dilatación de la aorta ascendente, sin cambios. Ateromatosis aorto-coronaria. Signos de trombosis crónica yugular derecha.